TC DE TÓRAX
HALLAZGOS: Tráquea y bronquios fuentes permeables, de calibre normal. Leve dilatación del esófago. Patrón reticular fino periférico, bilateral de escasa profusión. Engrosamiento pleural apical bilateral, asociado a opacidades pulmonares con bronquiectasias por tracción, sin cambios significativos. Bandas atelectásicas en língula, una de ellas asociada a bronquiectasia. No se identifica derrame pleural ni neumotórax. No se observan linfonodos mediastínicos mayores de 10 mm. Hernia diafragmática posterior izquierda, sin cambios. Corazón de tamaño normal. Derrame pericárdico leve, de mayor cuantía que en estudio previo. Persiste el nódulo calcificado de 6 mm en tejido adiposo epipericárdico izquierdo. Grandes vasos mediastínicos de calibre normal. Tronco de la arteria pulmonar mide 26 mm. Aorta de trayecto tortuoso, con placas de ateroma calcificadas. Lesión redondeada hipodensa a nivel del foramen vertebral izquierdo entre de T10 y T11. Esqueleto torácico sin lesiones infiltrativas. Discopatía degenerativa severa. Fracturas por compresión desde T3 a L2. Se identifican nuevas fracturas del arco posterior de la sexta y séptima costilla derechas, desplazadas. Secuelas de fractura en 5°. 6°, 9° costillas derechas y 4° y 9° costillas izquierdas. Fractura antigua del segmento medio del cuerpo del esternón y de la unión entre el manguito y cuerpo esternal, desplazadas. Lesión de aspecto quístico en el segmento IVb.
IMPRESIÓN: Engrosamientos pleuropulmonares apicales bilaterales con compatibles con fibroelastosis. Derrame pericárdico leve. Leve dilatación del esófago torácico. Fractura del arco posterior de la sexta y séptima costilla derecha. Lesión paravertebral izquierda entre T10-11, sin variación.